INFORME DE TC DE TÓRAX

HALLAZGOS:
Tráquea y grandes bronquios permeables, de calibre normal. Nódulo del lóbulo inferior izquierdo de 5 mm (imagen 198) sin cambios. Los dos nódulos ovalados asociado a una banda lineal cicatricial del lóbulo inferior izquierdo de 4 y 5 mm no han variado (imagen 195, 199). No observo nódulos pulmonares nuevos. El corazón y los vasos mediastino son de calibre y trayecto normal, hay calcificación moderada de la aorta torácica y arterias coronarias. Esclerosis calcificada moderada de la válvula aórtica. En la estructura ósea del tórax no observo lesiones destructivas. Reservorio subcutáneo pared torácica superior izquierda extremo distal del catéter en vena cava superior.

IMPRESIÓN:
Pequeños nódulos pulmonares, que permanecen estables. Moderada esclerosis cálcica de la válvula aórtica, ateromatosis aortocoronaria.